Tomografía computada de tórax
Descripción de hallazgos: Examen con falta de opacificación de las ramas arteriales pulmonares distales. No se observan defectos de llene en el árbol arterial pulmonar compatibles con trombos. Tronco de la arteria pulmonar de 28 mm de diámetro. Cámaras cardiacas de tamaño conservado, con relación VD/VI < 1. Grandes vasos mediastínicos sin alteraciones. Adenopatías paratraqueales derechas y subcarinales de similar tamaño. No se observa derrame pleural ni pericárdico. Árbol traqueo-bronquial principal permeable. Aumento de tamaño los focos de condensación asociado a leve mide media grado de ambos lóbulos inferiores. También se evidencia una mayor extensión de los focos en vidrio esmerilado de lóbulos superiores e inferiores, asociado a retículo y área de relleno alveolar, con patrón en "crazy-paving". Esqueleto torácico sin lesiones.
Impresión diagnóstica: En este contexto en estudio no muestra evidencias de tromboembolismo pulmonar. Aumento de tamaño de los focos de condensación y en vidrio esmerilado que compromete todos nódulos pulmonares, secundaria a neumonía por covid-19. El resto de estudio no presenta cambios significativos.